Descripción de hallazgos: Se logra adecuado contraste de la arteria pulmonar y sus ramas principales. No se observa defectos de llene sugerentes de trombos. Tronco de la arteria pulmonar de calibre normal. Corazón de tamaño normal, con una relación VD- VI menor de 1. Aorta torácica de calibre normal. Linfonodos mediastínicos de tamaño normal. Algunos linfonodos cervicales inferiores y supraclaviculares izquierdos, todos menores de 10 mm. Vía aérea principal permeables. No se observa focos de condensación ni nódulos pulmonares sospechosos. Fenómenos atelectásicos basales derechos. No se observa derrame pleural. Esqueleto torácico sin lesiones destructivas.
Impresión: Examen sin evidencias de tromboembolia pulmonar y sin hallazgos significativos.